INFORME DE TC DE TÓRAX

DESCRIPCIÓN DE HALLAZGOS:
Árbol traqueo-bronquial principal permeable. Dilatación bronquial en lóbulo inferior izquierdo. Pulmones sin imágenes de condensación. No han aparecido nódulos pulmonares de aspecto sospechoso. Imagen nodular poligonal y subpleural en segmento medial del lóbulo medio de 3mm, sin cambios y que puede corresponder a un linfonodo intrapulmonar. Pleura y pericardio sin alteraciones. Corazón de tamaño normal. Grandes vasos mediastínicos de tamaño y calibre normal. El tronco de la arteria pulmonar mide 22 mm. Linfonodos mediastínicos menores de 10mm. Pequeños linfonodos periesofágicos de 5 mm. Tiroides de tamaño aumentado con un gran nódulo heterogéneo del lóbulo izquierdo con extensión intratorácica. Cambio degenerativo de la columna dorsal de incurvación escoliótica. No observo lesiones óseas de aspecto agresivo.

IMPRESIÓN DIAGNÓSTICA:
Examen sin hallazgos de diseminación torácica. Bronquiectasias en lóbulo inferior izquierdo. Bocio nodular intratorácico.